Informe de TC de tórax
Descripción de hallazgos: Árbol tráqueo-bronquial principal permeable. Pulmones sin imágenes de condensación ni nódulos sospechosos. No se observa derrame pleural. Arco aórtico a derecha con arteria subclavia izquierda aberrante, dilatada en su región proximal, con un diámetro de 2 cm. No se observa linfonodos mediastínicos aumentados de tamaño. No se observan adenopatías supraclaviculares. Corazón de tamaño normal.
Impresión diagnóstica: Examen sin hallazgos sugerentes de diseminación secundaria en el tórax. Arco aórtico a derecha como variante.